Informe de TC de tórax
Hallazgos: Árbol traqueo-bronquial principal permeable. Tenue engrosamiento bronquial bilateral. Trazas de enfisema centro lobulillar. No se observan imágenes de condensación. Algunos nodulillos en vidrio esmerilado con distribución en árbol en brote de predominio en el lóbulo medio y en el segmento apicoposterior izquierdo. Superficies pleurales y pericardio sin alteraciones. Corazón de tamaño normal. Grandes vasos mediastínicos de trayecto y calibre normales. Linfonodos paraaórticos y paratraqueales derechos de hasta 6 mm. No se observan linfonodos hiliares aumentados de tamaño. Esqueleto torácico sin lesiones de aspecto agresivo. Espondilosis dorsal.
Impresión: Signos de bronquiolitis infecciosa. Enfisema pulmonar.